DESCRIPCIÓN DE HALLAZGOS:
Vía aérea central principal permeable. Foco de condensación y relleno alveolar del lóbulo medio y otras tenues opacidades en vidrio esmerilado en segmento superior de lóbulo inferior derecho y en el segmento anteromedial del lóbulo inferior izquierdo. No identifico nódulos pulmonares sospechosos. Quiste aéreo aislado en el lóbulo inferior derecho de 8 mm, inespecífico. Grandes vasos mediastínicos de calibre normal. Corazón de tamaño normal. Pequeñas adenopatías paratraqueales derechas de 10 mm, posiblemente reactivas. Superficies pleurales y pericardio sin alteraciones. Esqueleto torácico sin lesiones agresivas ni traumáticas evidentes.

IMPRESIÓN DIAGNÓSTICA:
Foco de condensación del lóbulo medio y otros focos aislados de aspecto inflamatorio infeccioso.